TC DE TÓRAX
HALLAZGOS: Adecuado contraste de arteria pulmonar y ramas principales. No se observa defectos de llene sugerentes de trombos. Tronco de la arteria pulmonar de calibre normal. Corazón de tamaño normal, con una relación VD-VI menor a uno. Aorta torácica de calibre conservado, con placas de ateroma parietales parcialmente calcificadas y en troncos supraaórticos. Linfonodos mediastínicos paratraqueales inferiores bilaterales e hiliares de hasta 10 mm. Vía aérea principal permeable, con engrosamiento bilateral de las paredes bronquiales. Bronquiectasias quísticas en el lóbulo inferior derecho. Opacidades nodulares centrolobulillares con distribución en árbol en brote y algunas áreas de relleno alveolar en la língula. Tenues densidades micronodulares centrolobulillares pulmonares bilaterales de predominio periférico, que pudieran estar en relación con hábito tabáquico. Enfisema pulmonar paraseptal y centrolobulillar bilateral. Patrón de atenuación en mosaico pulmonar bilateral, con menor número de estructuras vasculares en las áreas hipodensas. No se observa derrame pleural ni neumotórax. Aumento de tamaño de la glándula tiroides, con nódulos hipodensos bilaterales.
IMPRESIÓN: Examen sin evidencias de tromboembolismo pulmonar. Opacidades nodulares centrolobulillares y de relleno alveolar singulares, que impresionan de naturaleza inflamatoria - infecciosa. Enfisema pulmonar bilateral. Bronquiectasias en lóbulo inferior derecho. Signos de enfermedad de la vía aérea y bronquiolitis constrictiva. Ateromatosis cálcica aórtica y de troncos supraaórticos. Bocio nodular.